TC de tórax

Hallazgos:
Vía aérea principal permeable. No se observa focos de condensación. Nódulo pulmonar de 3 mm en el segmento anterior del lóbulo superior derecho (imagen 67). Nódulo de 5 mm en segmento medial del lóbulo medio (imagen 89). Nódulo de 6 mm en segmento lingular (imagen 77). Nódulo de 4 mm en el segmento ápico-posterior del lóbulo superior izquierdo (imagen 73). No se observa derrame pleural. Grandes vasos mediastínicos de trayecto y calibre conservados. Corazón de tamaño normal. Linfonodos mediastínicos paratraqueales inferiores bilaterales, hiliares derechos y paraesofágicos de hasta 8 mm a nivel paratraqueal izquierdo. Imagen nodular lobulada con densidad de líquido ubicada en el tejido adiposo paracardíaco derecho, de aproximadamente 40 mm en su diámetro mayor.

Impresión:
Nódulos pulmonares bilaterales de naturaleza indeterminada. Lesión quística paracardíaca derecha, posiblemente quiste pericárdico.